Tomografía computada de tórax
Hallazgos: Leve artefacto por movimiento respiratorio, lo que degrada la imagen. Árbol traqueo-bronquial principal permeable. Secreciones a nivel de carina y bronquio principal izquierdo. Tubo endotraqueal a 35 mm de la carina. Han aumentado de tamaño las áreas de relleno alveolar en lóbulos inferiores de predominio izquierdo. Nódulo pulmonar sólido de 9 mm en segmento anterior del lóbulo superior izquierdo. (Imagen 123), sin cambios. Ha aumentado el derrame pleural bilateral, que es de cuantía leve. Corazón de tamaño normal. Moderado a severo derrame pericárdico, de leve mayor cuantía. Grandes vasos mediastínicos de calibre y trayecto normales. Ateromatosis cálcica de aorta y de arterias coronarias. No se observa linfonodos mediastínicos mayores de 10 mm. Esqueleto torácico sin lesiones óseas traumáticas ni infiltrativas. Espondilosis dorsal y discreta disminución de altura cuerpos vertebrales dorsales medios. Catéter venoso central izquierdo con extremo distal en vena baquiocefálica izquierda. Sonda enteral con extremo distal en estómago.
Impresión diagnóstica: Leve derrame pleural bilateral, Focos de relleno alveolar y atelectasias bibasales. Moderado a severo derrame pericárdico. Nódulo pulmonar el lóbulo superior izquierdo, de carácter indeterminado, sin cambios. Ateromatosis cálcica aortocoronaria.